Tomografía computada de tórax

Descripción de hallazgos:
Estudio técnicamente adecuado, con buena opacificación de la arteria pulmonar y sus ramas. No se observan defecto de llene endoluminales en el árbol de la arteria pulmonar compatibles con trombos. El tronco de la arteria pulmonar mide 22 mm. Corazón aumentado de tamaño asociado a crecimiento de cámara ventricular derecha, con índice relación VD/VI mayor a 1. La arteria carótida común izquierda tiene su origen en el tronco braquio cefálico derecho. El resto de los grandes vasos mediastínicos de calibre y trayecto normales. Calcificaciones parietales de aorta y tronco de vasos supraaórticos. Se identifican adenopatías subcarinal e hiliar derecha de hasta 10 mm. Arbol tráqueo bronquial permeable. No se observan imágenes de condensación. Engrosamiento del intersticio intralobulillar con un patrón reticular predominantemente periférico y de lóbulos superiores, asociado a la presencia de algunas bronquiolectasias por tracción. No se identifican áreas de panalización. Tiroides aumentada de tamaño. Marcapaso en tejido subcutáneo de la región infraclavicular izquierda con electrodos en aurícula y ventrículo derechos. Esqueleto torácico sin lesiones de carácter traumático ni destructivo. Páncreas con algunas calcificaciones parenquimatosas a nivel de la cola y dos imágenes de aspecto quístico a nivel del cuerpo de 12 y 14 mm, de características no agresivas. No se identifica dilatación del conducto pancreático principal. Quistes renales derechos, el mayor en el tercio superior de 26 mm.

Impresión:
Estudio sin evidencias actuales de tromboembolismo pulmonar. Cardiomegalia asociado a signos de sobrecarga ventricular derecha. Enfermedad pulmonar difusa fibrosante de posible UIP. Ateromatosis aórtica y de troncos supraaórticos. Quistes renales derechos de aspecto simple. Imágenes de aspecto quístico en páncreas. Bocio tiroídeo.